Informe de TC de tórax

Hallazgos:
Adecuado contraste de la arteria pulmonar y sus ramas izquierdas. No se observa defectos de llene sugerentes de trombos. Tronco de la arteria pulmonar de calibre normal. Corazón de tamaño normal, con aumento de grosor de las paredes del VI. Calcificaciones en el plano valvular aórtico y en el anillo mitral. No se observa derrame pericárdico. Leve dilatación de la raíz aórtica y de la aorta ascendente. Signos de neumonectomía derecha. No se observa adenopatías. No se identifica derrame pleural izquierdo. Leve cantidad de líquido en el espacio pleural derecho, residual. No se observa neumotórax. Tráquea y árbol bronquial izquierdo permeables. No se observa focos de condensación. Ha aparecido pequeño nódulo pulmonar de 3 mm en el segmento anterior del lóbulo superior izquierdo (imagen 129). Bandas atelectásicas basales izquierdas. Resecciones costales y secuelas de fracturas a derecha. Se ha resuelto la colección en las partes blandas del hemitórax derecho. No se observa lesiones óseas infiltrativas. Hepatomegalia a expensas del lóbulo izquierdo.

Impresión:
Sin evidencias de tromboembolismo pulmonar. Signos de neumonectomía derecha. Aparición de pequeño nódulo pulmonar en el lóbulo superior izquierdo, de naturaleza indeterminada. Hipertrofia ventricular izquierda. Dilatación de raíz aórtica y aorta ascendente.